Tomografía computada de tórax

Hallazgos:
Examen técnicamente adecuado, con buena opacificación de la arteria pulmonar y sus ramas. No se observan defectos de llene en el árbol arterial pulmonar compatibles con trombos. Tronco de la arteria pulmonar de 32 mm de diámetro que se extiende a las ramas principales. Aumento de tamaño del ventrículo derecho, con relación VD/VI > 1. Resto de grandes vasos mediastínicos sin alteraciones. No se observan linfonodos mediastínicos aumentados de tamaño. Tiroides aumentada de tamaño, con extensión a mediastino anterior, identificando al menos un nódulo hipovascular en cada lóbulo, midiendo 5 mm a derecha y 10 mm a izquierda. Superficies pleurales y pericardio sin alteraciones. Árbol traqueo-bronquial principal permeable. Pulmones adecuadamente insuflados, sin imágenes de condensación ni nódulos. Esqueleto torácico sin lesiones traumáticas ni infiltrativas evidentes.

Impresión:
Examen sin evidencias de tromboembolismo pulmonar. Signos de hipertensión pulmonar. Bocio endotorácico, con nódulos tiroideos. Se sugiere estudio dirigido con ecografía.